Descripción de hallazgos: Árbol traqueo-bronquial principal permeable. Persiste el leve ascenso del hemidiafragma izquierdo. No se observa imágenes de condensación. Nódulos pulmonares derechos en segmento anterior del lóbulo superior y paracisural del segmento lateral del lóbulo medio sin cambios. No han aparecido nuevas lesiones nodulares. La opacidad pulmonar focal de aproximadamente 15 mm en el segmento posterior del lóbulo superior derecho no presenta variaciones. Atelectasia redonda en el segmento lingular inferior sin cambios. Atelectasia subsegmentaria basal lateral del lóbulo inferior izquierdo tampoco presenta cambios. No se observa derrame pleural ni pericárdico. Grandes vasos mediastínicos de trayecto y calibre normales. Catéter venoso central subclavio derecho con extremo en aurícula derecha. Corazón de tamaño normal. Pequeñas placas de ateroma calcificadas aórticas y de vasos supraaórticos. No se observa linfonodos mediastínicos aumentados de tamaño. Calcificación periarticular de 11 mm en hombro derecho. Fracturas antiguas de 6to y 7mo arco costales izquierdos. Esqueleto toráxico sin lesiones de aspecto sustitutivo. Pequeñas hernia diafragmática posteriores.
Impresión diagnóstica: Pequeños nódulos pulmonares derechos y opacidad focal pulmonar derecha estable en tamaño. Pequeña atelectasia redonda lingular sin cambios. Ateromatosis aórtica.